Hallazgos: Vía aérea principal permeable. Derrame pleural izquierdo moderado, con densidad de agua, de similar cuantía. Se ha resuelto el derrame pleural derecho. No han aparecido focos de condensación. Disminución de las opacidades nodulares y en vidrio esmerilado del lóbulo superior derecho. Estructuras del mediastino sin cambios. Se ha retirado la sonda enteral. No se observa neumotórax. Resto del estudio sin cambios significativos.